TOMOGRAFÍA COMPUTADA DE TÓRAX

DESCRIPCIÓN DE HALLAZGOS:
Vía aérea central permeable. No se observan imágenes de condensación. Se identifican dos pequeños nódulos en el lóbulo superior derecho, uno de 5 mm en segmento apical y de 4 mm en segmento anterior, este con aspecto de linfonodo. A izquierda en el segmento anteromedial del LII se observa un nódulo de 3 mm. Tenues opacidades micronodulares centro-lobulillares, de predominio apicales, hallazgo inespecífico. Leve derrame pleural bilateral asociado a atelectasias pasivas bilaterales. Grandes vasos mediastínicos de trayecto y calibre normales. Corazón de tamaño normal. No se observan linfonodos mediastínicos mayores de 10 mm.

IMPRESIÓN:
Pequeños nódulos pulmonares de naturaleza indeterminada. Leve derrame pleural bilateral asociado a atelectasias pasivas.